TC de tórax

Descripción de hallazgos:
Vía aérea principal permeable. No se observa imágenes de condensación. Pequeño nódulo pulmonar de 3 mm en el segmento apical del lóbulo superior derecho (imagen 78), presente en examen previo y sin cambios. Pequeña imagen nodular de 3 mm en el segmento basal anterior del lóbulo inferior derecho (imagen 214), con el aspecto de impactación mucosa. No han aparecido otros nódulos pulmonares evidentes. Pericardio y superficies pleurales sin alteraciones. Grandes vasos del mediastino permeables y de calibre conservado. Corazón de tamaño normal. No se observan adenopatías mediastínicas. Reservorio de quimioterapia en región pectoral derecha, con catéter con extremo distal insinuado en aurícula derecha. Esqueleto torácico sin lesiones de aspecto infiltrativas.

Impresión diagnóstica:
Pequeño nódulo pulmonar de lóbulo superior derecho, sin cambios.